Tomografía computada de tórax

Descripción de hallazgos:
Árbol traqueo-bronquial principal permeable. Pulmones hipoinsuflados. Focos de atenuación en vidrio esmerilado parcheados bilaterales de predominio en lóbulo superiores asociado a engrosamiento septal y a pequeños focos de condensación mal definidos, a ambos lados, especialmente en las bases.Atelectasias parciales de segmentos basales de ambos lóbulos inferiores. Corazón aumentado de tamaño, en forma global. Calcificaciones coronarias y en plano valvular aórtico. No hay derrame plaural ni pericárdico, tampoco neumotórax. Aumento de calibre del tronco de la arteria pulmonar, mide hasta 33 mm. Aorta de diámetro normal. Ateromatosis cálcica aórtica y de vasos supra aórticos. Linfonodo paratraqueal inferior derecho aumentado de tamaño, hasta 10 mm. Esqueleto torácico sin lesiones traumáticas ni infiltrativas evidentes.

Impresión diagnóstica:
Los hallazgos descritos en ambos pulmones son inespecíficos, podrían estar en contexto de edema intersticial, asociado a cambios inflamatorios-infecciosos. Cardiomegalia. Signos de hipertensión pulmonar. Linfonodo paratraqueal derecho aumentado de tamaño. Ateromatosis aorto-coronaria y de vasos supra aórticos.